DESCRIPCIÓN DE HALLAZGOS: Árbol tráqueo-bronquial principal permeable. No se observa imágenes de condensación. Nódulos pulmonares conocidos en los segmentos apical y posterior del lóbulo superior derecho y en el segmento inferior de la língula, actualmente miden 3, 4 y 3 mm respectivamente (imagen 51, 121 y 181), sin cambios significativos. No se observa nuevos nódulos. Nódulos pulmonares calcificados bilaterales, sin variaciones. Superficies pleurales y pericárdica sin alteraciones. No se observa derrame pleural. Corazón de tamaño normal. No se observa derrame pericárdico. Menor calibre las venas braquiocefálica derecha y parte de la vena cava superior, como signo de trombosis crónica. Restantes vasos mediastínicos de trayecto y calibre conservado. Calcificaciones parietales en aorta, vasos coronarios y supraaórticos. Persiste imagen residual de trombo lineal en la rama para el lóbulo inferior izquierdo. No se observa linfonodos mediastínicos ni hiliares mayores a 10 mm de diámetro. Esqueleto torácico sin lesiones traumáticas ni agresivas evidentes. Cambios degenerativos de la columna dorsal. Reservorio de quimioterapia en la región pectoral derecha, con el extremo distal del catéter en la vena cava superior.
IMPRESIÓN DIAGNÓSTICA: Estabilidad de los pequeños nódulos pulmonares conocidos. Resto de estudio sin cambios.